INFORME DE TC DE TÓRAX
HALLAZGOS: Árbol tráqueo-bronquial principal permeable. Grandes vasos mediastínicos de trayecto y calibre normal. Pulmones bien insuflados, sin imágenes de condensación. En segmento posterior de LSD se observa un nódulo de 7 mm en vidrio esmerilado. Se observan dos nódulos de 2 mm en segmento lateral de LM. No se observa derrame pleural. No se observa linfonodos mediastínicos aumentados de tamaño. Cambios degenerativos en columna dorsal. Corazón de tamaño normal.
IMPRESIÓN: Nódulos pulmonares de naturaleza indeterminada.